TC DE TÓRAX

DESCRIPCIÓN DE HALLAZGOS:
Examen artefactuado por movimientos respiratorios. Árbol traqueo-bronquial principal permeable. Pulmones poco insuflados. Enfisema paraseptal bilateral, más acentuado apical derecho. Engrosamientos septales lisos interlobulillares bilaterales de predominio en lóbulo medio. Bandas atelectásicas subsegmentaria basal izquierda. No se observan focos de condensación ni nódulos sospechosos. Derrame pleural izquierdo de mínima cuantía. No se observa derrame pericárdico. Corazón de tamaño normal. Grandes vasos mediastínicos de trayecto y calibre normales. Ateromatosis cálcica en cayado de la aorta, aorta descendente, origen de arteria subclavia derecha y en la coronaria izquierda. No se observan linfonodos mediastínicos aumentados de tamaño. Aplastamiento del cuerpo vertebral de L1. Resto de columna vertebral con cambios degenerativos multisegmentarios de predominio superior. Hígado de contornos nodulares y con severa cantidad de líquido ascítico intraabdominal.

IMPRESIÓN:
Enfisema paraseptal. Hallazgos en el parénquima podría corresponder a incipientes signos de congestión pulmonar. Mínimo derrame pleural izquierdo. Ateromatosis calcificada aortocoronaria y en subclavia derecha. Fractura por insuficiencia del cuerpo de L1, de aspecto antiguo. Cirrosis hepática con ascitis severa.